TC de tórax
Hallazgos: Árbol traqueo-bronquial principal permeable. Pulmones adecuadamente insuflados. No se observan imágenes de condensación ni nódulos de aspecto sospechoso. Pequeño nódulo pulmonar subpleural de 3 mm apical derecho (imagen 69), inespecífico. Pequeñas bandas atelectásicas en lóbulos superiores y língula. Superficies pleurales y pericardio sin alteraciones. Grandes vasos mediastínicos de calibre y trayecto normales. Tenues placas ateromatosas hipodensas aórticas y en arteria subclavia izquierda, con pequeñas calcificaciones. En este estudio no se identifican defectos de llene endoluminales en el árbol arterial bronquial evaluable que sugieran la presencia de trombos. Corazón de tamaño normal. Sin imágenes sugerentes de trombos intracavitarios. No se observan linfonodos mediastínicos aumentados de tamaño ni hiliares Esqueleto torácico sin lesiones de aspecto destructivo evidentes. Pequeño nódulo tiroideo hipodenso derecho de 4 mm.
Impresión diagnóstica: Leve ateromatosis aórtica y de vasos supraaórticos.